Tomografía computada de tórax
Hallazgos: En este examen nuevamente es visible un flap de disección que se inicia inmediatamente distal a la emergencia de la subclavia izquierda, y se extiende hasta la aorta abdominal proximal a la emergencia de las arterias renales. El lumen falso se encuentra trombosado en menos de un 10%, sin cambios respecto a estudio previo. El diámetro máximo de la aorta se encuentran en la aorta descendente y es de aproximadamente 45 mm, lo que no ha variado. El flap de disección se observa engrosado y parcialmente calcificado, sin cambios. Los troncos supra aórticos se presentan permeables. Placa blanda cercana al origen de la arteria mesentérica superior, parcialmente obstructiva. Aorta ascendente sin evidencias de disección ni hematoma. Calcificaciones en las arterias coronarias. Persisten los nódulos pulmonares de menos de 4 mm, sin cambios. Arteria pulmonar de calibre normal. No hay adenopatías mediastínicas.
Impresión: Control de disección aórtica tipo B, que no presenta cambios evolutivos, respecto a control del año 2013.